INFORME DE TC DE TÓRAX

HALLAZGOS:
Vía aérea principal permeable. No se observa focos de condensación ni nódulos sospechosos. Cambios quirúrgicos de lobectomía media. El nódulo ovalado con densidad partes blandas adyacente al plano de sutura ha permanecido estable desde noviembre de 2016, mide 24 mm en su eje mayor en el plano axial. No se observa derrame pleural. Superficie pleural lisa. Grandes vasos mediastínicos permeables y de calibre conservado. Corazón de tamaño normal, sin derrame pericárdico. No se observa adenopatías mediastínicas o hiliares. Pequeña calcificación mamaria derecha, inespecífica. Esqueleto torácico sin lesiones infiltrativas.

IMPRESIÓN:
Control de cáncer pulmonar operado, sin evidencia de recidiva. Estabilidad del nódulo de aspecto cicatricial en relación el plano de sutura.